TC de tórax

Hallazgos:
Hernia hiatal con ascenso del fondo gástrico al tórax. Engrosamiento parietal irregular en el tercio inferior esofágico, de 6mm, asociado a dilatación proximal, de aspecto neoplásico. Linfonodos periesofágicos bilaterales aumentados de tamaño de hasta 7mm. Árbol tráqueo-bronquial principal permeable, con engrosamiento difuso de las paredes bronquiales. La tráquea presenta disminución de su diámetro transversal. Severo enfisema paraseptal y centrolobulillar bilateral de predominio en lóbulos superiores con algunas bulas, la mayor de 59mm en el LII. Atelectasias subsegmentarias basal izquierda y en el lóbulo medio. Pequeños nódulos bilaterales de hasta 4 mm (imagen 62, 83 y 103). Hay un nódulo sólido de contornos lobulados, de 13 mm en el segmento basal posterior del LID Placas pleurales bilaterales en el LSD y en el segmento basal del LID y engrosamiento pleural liso basal izquierdo con calcificaciones a nivel de la pleura diafragmática izquierda. Corazón de tamaño normal. Grandes vasos mediastínicos de trayecto y calibre normal. Calcificaciones en arterias coronarias. Esqueleto torácico sin lesiones traumáticas ni destructivas evidentes.

Impresión diagnóstica:
Engrosamiento parietal esofágico que pudiese ser de origen maligno. Hernia hiatal. Enfisema pulmonar buloso. Nódulos pulmonares de de naturaleza indeterminada que pueden corresponder a implantes secundarios. Placas pleurales bilaterales que por sus características sugieren enfermedad pleural relacionada al asbesto.